Informe de TC de tórax

Hallazgos:
Tráquea y bronquios principales permeables. Numerosas bronquiectasias predominantemente cilíndricas presentes en ambos lóbulos superiores, lóbulo medio y língula, asociado impactación mucosa distal. Atelectasia cicatricial de segmento medial del lóbulo medio, mas evidente que en estudio previo disponible, y algunas bandas subsegmentarias a nivel de la língula. No observo masas pulmonares. No observo derrame pleural. La aorta torácica es de calibre normal, presentando placas ateromatosas parietales a nivel del arco y aorta descendente, las arterias bronquiales presentan un calibre dentro de lo normal, destacando una arteria bronquial derecha algo más prominente (2 mm), la cual se origina del aspecto lateral derecho de la aorta a nivel del istmo. La arteria bronquial izquierda es filiforme. No observo colaterales sistémicas ni signos de malformación vascular. Arteria pulmonar de calibre normal, de calibre permeable al igual que sus ramas principales. Cámaras cardiacas de tamaño conservado. Esófago torácico de características normales.

Impresión diagnóstica:
Extensas bronquiectasias bilaterales en lóbulos superiores, lóbulo medio y língula asociado a imágenes de impactación mucosa distal, sin variación significativa. Se ha hecho más evidente atelectasia cicatricial de segmento medial del lóbulo medio. Prominencia de la arteria bronquial derecha, sin alcanzar rango de dilatación patológica.